Hallazgos:
Tráquea y bronquios principales permeables. No se observan imágenes de condensación, derrame pleural ni nódulos pulmonares de aspecto sospechoso. Leve enfisema paraseptal y minimo de enfisema centrolobulillar en lóbulos superiores, sin cambios respecto a estudio previo. Se mantienen sin cambios las tenues densidades reticulares intralobulillares corticales en el lóbulo inferior derecho. Corazón de tamaño normal. No se observa derrame pericárdico. Grandes vasos mediastínicos de trayecto y calibre normales. Adenopatías hiliares derechas de hasta 11 mm, sin cambios. No se observa otros linfonodos mediastínicos mayores a 10 mm. Tiroides aumentada de tamaño con pequeños nódulos tiroideos bilaterales hipodensos. Leve aumento de densidad de los elementos posteriores del cuerpo vertebral T9 y discreta disminución de altura del aspecto posterior del cuerpo T10, sin cambios.

Impresión:
Adenopatías hiliares derechas sin cambios. Leve enfisema pulmonar. Compromiso intersticial subpleural en el LID con patrón indeterminado, sin cambios.